Tomografía computada de tórax

Hallazgos:
No se observan defectos de llene en el árbol arterial pulmonar compatibles con trombos. Tronco de la arteria pulmonar de 23 mm de diámetro. Cámaras cardiacas de tamaño conservado, con relación VD/VI < 1. Grandes vasos mediastínicos sin alteraciones. No se observan linfonodos mediastínicos aumentados de tamaño. Pericardio sin alteraciones. Leve derrame pleural izquierdo. Árbol traqueo-bronquial principal permeable. Bandas atelectásicas subsegmentarias basales bilaterales. No se observan nódulos mayores a 4mm. Esqueleto torácico sin lesiones traumáticas ni infiltrativas evidentes. Nódulo tiroídeo izquierdo, hipodenso, de 7mm.

Impresión:
Examen sin evidencias de tromboembolismo pulmonar. Leve derrame pleural izquierdo. Bandas atelectásicas subsegmentarias basales bilaterales. Nódulo tiroídeo izquierdo.